Hallazgos: Arbol tráqueo-bronquial principal permeable. Pulmones hipoinsuflados, se observa extensas condensaciones y atelectasia de ambos lóbulos inferiores y opacidades en relleno alveolar difusas en ambos lóbulos superiores. Banda atelectásica en el lóbulo medio. No se observan signos de neumotórax. Moderado derrame pleural. Corazón de tamaño normal. Leve derrame pericárdico. Grandes vasos mediastínicos sin alteraciones. Origen bovino de la arteria carótida común izquierda. No se observan linfonodos mediastínicos aumentados de tamaño. Catéter venoso central izquierdo con extremo distal insinuado en la aurícula derecha. Severa escoliosis tóraco-lumbar que altera la anatomía normal. Elementos de osteosíntesis en columna torácica.
Impresión: Foco de condensación y atelectasia en ambos lóbulos inferiores y focos de relleno alveolar lóbulos superiores, de posible origen inflamatorio-infeccioso. Banda atelectásica en el lóbulo medio. Moderado derrame pleral bilateral. Leve derrame pericárdico. Severa escoliosis toraco-lumbar con elementos de osteosíntesis.